Informe de TC de tórax

Hallazgos:
Examen tecnicamente adecuado, con buena opacificación del tronco pulmonar y sus ramas. No se observan defectos de llene en árbol arterial pulmonar que sugieran tromboembolismo pulmonar. El tronco arterial pulmonar mide 25 mm. Corazón de tamaño normal. Cámaras cardiacas de tamaño conservado, con relación VD/VI < 1. Tráquea y bronquios principales permeables. Opacidades lineales subpleurales mal definidas en zonas posteriores de ambos lobulos inferiores y posterolaterales del lóbulo superior izquierdo, inespecíficas. Atelectasias subsegmentarias en el lóbulo medio, língula y segmentos basales de ambos lóbulos inferiores. Leve a moderado derrame pleural bilateral, mayor a izquierda. Superficie pericárdica de aspecto normal. No se observan nódulos pulmonares sospechosos en este examen. Grandes vasos mediastínicos de trayecto y calibre normales. Arteria pulmonar de tamaño conservado. Ateromatosis aortica calcificada. No se observan linfonodos aumentados de tamaño. Cambios degenerativos en columna dorsal. Esqueleto torácico sin lesiones traumáticas o que sugieran infiltración.

Impresión:
Examen sin evidencias de tromboembolismo pulmonar. Leve derrame pleural bilateral, mayor a izquierda asociada a atelectasias subsegmentarias bilaterales. Ateromatosis aortica.